Tomografía computada de tórax

Hallazgos:
Árbol traqueo-bronquial principal permeable. Pulmones sin imágenes de condensación. Nódulo pulmonar de 4 mm en segmento posterior del lóbulo superior derecho (imagen 84). Otro pequeño nódulo paracisural de 3 mm en el segmento basal anterior del lóbulo inferior derecho (imagen 156). Pequeño nódulo en vidrio esmerilado de 5 mm en el segmento lingular (imagen 148). Superficies pleurales y pericardio sin alteraciones. Corazón de tamaño normal. Calcificaciones coronarias. Grandes vasos mediastínicos de trayecto y calibre normales. No se observa linfonodos mediastínicos aumentados de tamaño. Linfonodos cervicales inferiores y retropectorales izquierdos de hasta 16 mm. Esqueleto torácico sin lesiones traumáticas ni infiltrativas evidentes. Hernia hiatal por deslizamiento. Clips quirúrgicos en la curvatura mayor gástrica. Nódulo nódulos calcificados mamarios bilaterales. Pequeño nódulo hipodenso tiroideo derecho. Nódulo bien delimitado de baja densidad en el tejido adiposo subcutáneo del hipocondrio izquierdo.

Impresión:
Pequeños nódulos pulmonares bilaterales de naturaleza indeterminada. Adenopatías cervicales inferiores y retropectorales izquierdas. Hernia hiatal por deslizamiento. Nódulo subcutáneo en hipocondrio izquierdo, inespecífico.